TC DE TÓRAX

DESCRIPCIÓN DE HALLAZGOS:
Árbol traqueo-bronquial principal permeable. Se identifica numerosos micronódulos pulmonares bilaterales, de predominio en las regiones medias y superiores algunas de las cuales presentan ubicación son pleural. Además se observan nódulos sólidos en ambos campos pulmonares de mayor tamaño que miden hasta 5 mm. No se identifican imágenes de condensación, derrame pleural ni neumotórax. Superficies pleurales y pericardio sin alteraciones. Corazón de tamaño normal. Grandes vasos mediastínicos de trayecto y calibre normales. No se observan adenopatías hiliares o mediastínicas. Linfonodos cervicales inferiores y axilares normales. Esqueleto torácico sin lesiones traumáticas ni infiltrativas evidentes. Leve espondilosis dorsal.

IMPRESIÓN:
Pequeños nódulos pulmonares bilaterales que impresionan en el contexto de una silicosis.